Informe de TC de tórax
Hallazgos: Tráquea y bronquios principales permeables, de paredes engrosadas. Ascenso de la cúpula frénica derecha. Atelectasia parcial del lóbulo inferior derecho y atelectasias segmentarias en lóbulo medio y lóbulo inferior izquierdo. No se observa focos de condensación ni nódulos pulmonares de morfología sospechosa, tampoco signos enfermedad pulmonar intersticial. Líquido pleural laminar derecho. Grandes vasos mediastínicos permeables y de calibre normal. Corazón de tamaño normal, no se observa derrame pericárdico. Placas de ateroma no calcificadas parietales en los troncos supraaórticos. Linfonodos mediastínicos menores de 10 mm. Pequeñas adenopatías axilares bilaterales de hasta 14 mm. No se observa lesiones óseas de carácter agresivo. Leve acuñamiento anterior del cuerpo vertebral T11, de aspecto degenerativo Cálculo calcificado en el lumen vesicular. Pequeño nódulo sólido suprarrenal izquierdo de 9 mm.
Impresión diagnóstica: Pequeñas adenopatías axilares. Atelectasias bilaterales. Colelitiasis. Pequeño nódulo suprarrenal izquierdo.